HALLAZGOS:
Árbol tráqueo-bronquial principal permeable. Esófago con moderado aire en su interior, con dilatación en su porción distal. Grandes vasos mediastínicos de trayecto y calibre normal. Tronco arteria pulmonar 22 mm, aorta ascendente 28 mm y descendente 29 mm. Pulmones bien insuflados, sin imágenes de condensación. En las regiones posteriores de los lóbulos inferiores se aprecian opacidades reticulares escasas y vidrio esmerilado sin cambios respecto a TC del 2007 No se observa derrame pleural. No se observa linfonodos mediastínicos aumentados de tamaño. Corazón de tamaño normal. No hay nódulos pulmonares mayores a 3 mm.

IMPRESIÓN:
Enfermedad pulmonar difusa estable, probable NSIP. Dilatación esofágica distal